Tomografía computada de tórax
Hallazgos: Árbol tráqueo-bronquial principal permeable. Pulmones bien insuflados, con opacidad en vidrio esmerilado difusa con una gradiente apicobasal y asociado a algunos lobulillos hiperlucidos de predominio en ambas bases. No se observa derrame pleural. Linfonodos paratreaqueales superiores e inferiores derechos, subaorticos y subcarinales de hasta 8 mm. Dilatación del tronco de la arteria pulmonar, mide 32 mm. Corazón de tamaño normal.
Impresión: Compromiso pulmonar difuso con patrón de extenso vidrio esmerilado, en el contexto plantea neumonia intersticial por hipersensibilidad e infección por germen oportunista entre los diagnósticos diferenciales. Dilatación de la arteria pulmonar.